TOMOGRAFÍA COMPUTADA DE TÓRAX

DESCRIPCIÓN DE HALLAZGOS:
Tráquea y bronquios principales permeables. Tronco de arteria pulmonar mide 22 mm. Sin imágenes sugerentes de trombos. Aorta de calibre y trayecto conservados. No se observan focos de condensación, Múltiples nódulos pulmonares bilaterales de pequeño tamaño, inespecíficos. Nódulos referidos en estudio previo (imagen 222 y 225) de 3mm, sin cambios. Los de diámetro mayor de 4, 5 y 5,5 mm ( imágenes 114 y 212 respectivamente) impresionan de aspecto solido. Sin cambios respecto a estudio previo. Nódulos epipericardicos derechos de 12 y 8 mm de diámetro, presentes previamente, sin cambios. No se constata aparición de nuevos nódulos pulmonares. No se observa derrame pleural. No se observan linfonodos mediastínicos ni hilares aumentados de tamaño. Escasas calcificaciones parietales aorticas. Corazón de tamaño conservado, sin signos de derrame pericardico. Persisten las lesiones óseas de aspecto secundario, de predominio esclerótico en este control. Sin otras óseas lesiones traumáticas. Tiroides aumentada de tamaño y heterogénea, con nódulo hipodenso mejor definido de 2,5 mm en lóbulo izquierdo.

IMPRESIÓN:
Nódulos pulmonares de aspecto solido sin cambios. Adenopatías paracardíacas sin cambios Metástasis óseas de similar tamaño, de predominio esclerótico a este control.